Informe de TC de tórax
Hallazgos: Válvula aórtica: tricúspide, con engrosamiento y calcificación de los velos, y un rafe parcial entre los velos coronario derecho e izquierdo. medición anillo valvular aórtico: diámetros: 24.5 x 22.7 área: 441 mm² perímetro: 76 mm distancia anillo -coronaria derecha: 15 distancia anillo -coronaria izquierda: 11 Ángulo mejor proyección de trabajo: Oblicua anterior izquierda 11°, craneal 12°. Senos: 30 mm unión sino tubular: 23 aorta ascendente (a 4 cm del anillo): 30 Arco aórtico: calcificación leve - aorta descendente torácica diámetro mínimo: 19 mm aorta abdominal diámetro mínimo: 11 mm aneurisma de aorta abdominal: ausente Estenosis de arteria renal de 50%: NO accesos iliofemorales: diámetro mínimo a derecha: 5.2 mm en segmento -iliaco externo - . diámetro mínimo a izquierda: 5 mm en segmento -iliaco externo - . Tortuosidad a derecha: leve tortuosidad a izquierda: leve calcificación a derecha: leve Calcificación a izquierda: leve Otros hallazgos: Cirugía de revascularización miocárdica. Voluminoso fecaloma recto sigmoideo. Leve ascitis pélvica.
Impresión: Ateromatosis aortoilíaca, Accesos iliofemorales de pequeño tamaño constitucional. Enfermedad coronaria, cirugía de revascularización miocárdica.